TC DE TÓRAX

DESCRIPCIÓN DE HALLAZGOS:
Tráquea y bronquios principales de calibre normal. Impactación mucosa de la vía aérea distal en el segmento posterior del lóbulo inferior izquierdo. No se observan focos de condensación ni nódulos pulmonares. Superficies pleurales normales. Grandes vasos de configuración y calibre conservado. Corazón de tamaño normal. No se observan linfonodos hiliares o mediastínicos aumentados de tamaño.

IMPRESIÓN:
Impactación mucosa de la vía aérea en el lóbulo inferior izquierdo. No se observan otros hallazgos.